Informe de TC de tórax

Descripción de hallazgos:
Examen técnicamente adecuado. Tronco de la arteria pulmonar permeable y de calibre adecuado, mide 32 mm. No se observan imágenes de tromboembolismo pulmonar. Árbol traqueobronquial principal permeable. Grandes vasos mediastínicos de trayecto y calibre normal. Se observan algunos septos engrosados en ambas bases pulmonares, mayores a izquierda. Pequeñas densidades centrolobulillares, algunas con morfología de árbol en brote en el segmento posterior del lóbulo superior derecho. No se observa derrame pleural. No se observa linfonodos mediastínicos aumentados de tamaño. Corazón aumentado de tamaño, lo que está dado principalmente por el crecimiento de cavidades izquierdas. No se observan trombos intracavitarios. Ateromatosis aórtica.

Impresión:
Examen negativo para TEP. Aumento de tamaño de cavidades cardiacas izquierdas. .